Tomografía computada de tórax

Hallazgos:
Tráquea y bronquios principales permeables. No se observan focos de condensación pulmonar. Se observan varios nódulos no calcificados en ambos pulmones, el mayor de ellos de 5 mm en el segmento superior del lóbulo inferior derecho. Linfonodos mediastínicos menores de 10 mm. Aorta y vena cava superior permeables. Corazón de tamaño normal.

Impresión:
Múltiples nódulos pulmonares bilaterales, el mayor de ellos de 5 mm a derecha, probablemente implantes secundarios.